Informe de TC de tórax

Antecedentes clínicos de Obs TEP. Hallazgos. Adecuado contraste arteria pulmonar y sus ramas. Dilatación y defectos de llene tromboembólicos en arterias segmentarias de los lóbulos inferiores y de la língula, con extensión a ramas subsegmentarias. Arteria pulmonar de calibre normal, mide 26 mm. Opacidad parenquimatosa pequeña periférica de base pleural en segmento basal lateral del lóbulo inferior derecho. No se identifican otras áreas de condensación. No evidencias de derrame pleural. Corazón de tamaño normal. Aorta de calibre y trayecto normales. No se identifica adenopatías en mediastino. No hay evidencias de lesiones óseas. Esteatosis hepática difusa moderada. Nefrolitiasis izquierda de 3 mm.

Impresión:
Tromboembolismo pulmonar agudo segmentario bilateral. No hay evidencias de sobrecarga ventricular derecha. Pequeño infarto pulmonar en el lóbulo inferior derecho.